INFORME DE TC DE TÓRAX
HALLAZGOS: Árbol traqueo-bronquial principal permeable. Pulmones sin imágenes de condensación ni nódulos de aspecto sospechoso. Finas bandas atelectásicas bibasales. Superficies pleurales y pericardio sin alteraciones. Corazón de tamaño normal. Grandes vasos mediastínicos de trayecto y calibre normales. Adenopatías epicárdicas y retroesternales de mide hasta 15 mm de diámetro menor. No se observan otros linfonodos mediastínicos aumentados de tamaño. Cambio degenerativos de la columna dorsal, osificación del ligamento longitudinal anterior, con los caracteres de DISH.
IMPRESIÓN: Adenopatías epicárdicas y retroesternales, inespecíficas.